TC DE TÓRAX

DESCRIPCIÓN DE HALLAZGOS:
Árbol tráqueo bronquial principal permeable. No se identifican focos de condensación ni nódulos pulmonares sospechosos. Pequeño nódulo de 2 mm poligonal y pericisural en lóbulo inferior izquierdo, con las características de un linfonodo intrapulmonar. Superficies pleurales y pericardio sin alteraciones. Corazón de tamaño normal. Calcificaciones en vasos coronarios. Grandes vasos mediastínicos de trayecto y calibre normal. El tronco de la arteria pulmonar mide 27 mm. Placas ateromatosas calcificadas aórticas No se observan linfonodos mediastínicos mayores de 10 mm. Lesión lítica no asociada a masa de partes blandas en el aspecto anteroinferior del cuerpo vetebral de T9. Cambios degenerativos en columna dorsal.

IMPRESIÓN:
Enfermedad ateromatosa de vasos coronarios. Ateromatosis aórtica. Lesión lítica en cuerpo vertebral dorsal que se sugiere estudiar con RM con contraste. ¿Inflamatorio infeccioso? ¿Vértebra limbus?